TC DE TÓRAX

DESCRIPCIÓN DE HALLAZGOS:
Árbol tráqueo-bronquial principal permeable. Han regresado casi en su totalidad los focos de condensación en lóbulo medio e inferior derecho, persistiendo opacidades lineales y en vidrio esmerilado asociado a engrosamiento septal en lóbulo inferior. Aorta con engrosamiento parietal concéntrico difuso, que compromete desde la raíz hasta la aorta abdominal, con extensión hacia los tronco supraaórticos, Arteria pulmonar permeable y de calibre normal a nivel del tronco con aumento de grosor parietal y disminución de calibre de la arteria lobar inferior derecha sin cambios con respecto a estudio previo. No se observa derrame pleural. Adenopatias mediastinicas paravertebrales, prevasculares, subaorticas, sin cambios. Corazón de tamaño normal.

IMPRESIÓN:
Regresión de focos de condensación de lóbulo medio e inferior. Signos de arteritis de la aorta, troncos supraaorticos y ramas de arteria interlobar derecha sin cambios. Adenopatias mediastinicas.